Hallazgos: La aorta ascendente presenta leve dilatación, mide 4,1 cm de diámetro. La aorta descendente mide 2,9 cm. Calcificación y engrosamiento de los velos valvulares aórticos, hallazgos que sugieren algún grado de estenosis aórtica. Placas de ateroma calcificadas en el cayado aórtico. Troncos supraaórticos permeables y de calibre normal. Dilatación de la aurícula izquierda con un volumen aproximado de 158 ml. El ventrículo izquierdo es de tamaño normal. No se observa derrame pericárdico. Arteria pulmonar de morfología y tamaño conservado. No se observan linfonodos hiliares o mediastínicos aumentados de tamaño. Tráquea y bronquios principales permeables y de calibre normal. No se observan nódulos pulmonares. Superficies pleurales normales. En el lóbulo tiroideo derecho se observa un nódulo de 13 mm y en el izquierdo un nódulo de 10 mm. Quiste renal izquierdo.
Impresión diagnóstica: Calcificaciones en los velos valvulares aórticos y leve dilatación de aorta ascendente que sugiere una estenosis aórtica. Ateromatosis aórtica. Dilatación auricular izquierda.